HALLAZGOS: Árbol traqueo-bronquial principal permeable. Discreto engrosamiento de paredes bronquiales. Pulmones sin imágenes de condensación. Nódulos pequeños de 3 mm en el LSI (imagen 100 y 103), y otro nódulo de 2 mm en el LM (imagen 186) sin cambios con respecto a examen previo. No han aparecido nuevos nódulos. Tenues opacidades en vidrio esmerilado basales y periféricas a derecha sin cambios. Superficies pleurales y pericardio sin alteraciones. Corazón de tamaño normal. La aorta ascendente mide 40 mm. Restantes vasos mediastínicos de calibre y trayecto normales. Ateromatosis cálcica aortocoronaria. Linfonodos hilares derechos y mediastínicos aumentados de tamaño, el mayor mide 14 mm en la región paratraqueal inferior derecha, de iguales características. Espondilosis dorsal. Esqueleto torácico sin lesiones traumáticas ni infiltrativas. Reservorio de quimioterapia en la pared torácica izquierda, con extremo distal en tronco venoso braquiocefálico izquierdo. Signos de esófago - entero anastomosis.
IMPRESIÓN DIAGNÓSTICA: Nódulos pulmonares bilaterales, estables. Linfonodos hiliares derechos y mediastínicos aumentados de tamaño, estables. Opacidades basales derechas que pueden corresponder a mínima fibrosis. Ateromatosis cálcica aortocoronaria. Leve dilatación de aorta ascendente.